Tomografía computada de tórax

Hallazgos:
Árbol traqueo-bronquial principal permeable. Derrame pleural bilateral leve, asociado a atelectasias pasivas bibasales, algo mayor a izquierda. Pequeños focos de condensación pulmonar bilaterales. En el segmento superior de LID (imagen 62) un nodulo solido de 5 mm . Defectos de llene central en las arterias para los segmentos basales lateral y posterior del LID. Corazón de tamaño normal con relación VD/VI < 1. Tronco de la arteria pulmonar de calibre normal, mide 22 mm de diametro. Pericardio sin alteraciones. Resto de los grandes vasos mediastínicos de trayecto y calibre normales. No se observan linfonodos mediastínicos aumentados de tamaño. Tiroides de aspecto normal. Luxacion anterior de cabeza humeral izquierda, con signos de fractura impactada de su cara posterior. Resto de esqueleto torácico sin lesiones traumáticas ni infiltrativas evidentes.

Impresión diagnóstica:
Tromboembolismo pulmonar de las ramas para los segmentos basales del lobulo inerior derecho según lo descrito, de aspecto agudo, sin signos de sobrecarga ventricular derecha. Derrame pleural bilateral leve asociado a bandas atelectasicas bibasales. Luxación glenohumeral anterior subcoracoidea.